Informe de TC de tórax
Hallazgos: La mayoría de los pequeños nódulos menores de 3 mm que se visualizaban en examen previo, no presentan variaciones. Algunos de ellos ya no son visibles. El nódulo de mayor tamaño se observa en el segmento ápico posterior del lóbulo superior izquierdo, mide 7 mm y no presenta cambios. No han aparecido nuevos nódulos. Cambios de aspecto cicatricial en lóbulo superior derecho, sin cambios al comparar con estudio anterior. No se observan focos de condensación. Broncocele en el lóbulo medio. Grandes vasos de configuración y calibre conservado. No se observan linfonodos hiliares o mediastínicos aumentados de tamaño. Cambios post quirúrgicos en la región dorsal superior derecha, asociado a enfisema subcutáneo.
Impresión diagnóstica: Pequeños nódulos pulmonares sin cambios al comparar con estudio anterior. Algunos pequeños nódulos, actualmente ya no se visualizan.